TC de tórax
Hallazgos: Árbol tráqueo-bronquial principal permeable. Tubo endobronquial a 30 mm de la carina. Pulmones bien insuflados. El lóbulo superior derecho, de volumen disminuido, presenta densidades lineales irregulares que traccionan al hilio y las cisuras, de aspecto cicatricial. Disminución de volumen del lóbulo medio. Enfisema centroacinar y paraseptal. Atelectasias basales posteriores en ambos lóbulos inferiores. Derrame pleural de moderada cuantía, mayor a derecha. No se observa linfonodos mediastínicos mayores de 10 mm. Grandes vasos mediastínicos de trayecto y calibre normal. Placas de ateroma en pared aórtica, algunas calcificadas. Corazón de tamaño normal. Vía venosa central yugular derecha con extremo distal en vena cava superior. Sonda esofágica avanzada hasta el abdomen.
Impresión: Densidades de aspecto cicatricial del lóbulo superior derecho. Enfisema moderado. Derrame pleural bilateral de moderada cuantía a derecha y leve a izquierda. Atelectasias bibasales. Ateromatosis aórtica.